TC DE TÓRAX
HALLAZGOS: Árbol traqueo-bronquial principal permeable. Pulmones adecuadamente insuflados, no se observa imágenes de condensación. Nódulos pulmonares bilaterales de distribución aleatoria, dentro de los que destacan nódulo solido de 14 mm en el LID (imagen 175), nódulo de 7 mm en segmento basal posterior del LID (imagen 245) y nódulo de 11 mm del segmento basal posterior del LID (imagen 265), todos ellos sin cambios significativos. Ha aparecido pequeño nódulo de 3 mm en el segmento apical del lóbulo superior derecho (imagen 104). Han aumentado de tamaño nódulo de 5 mm en LII (imagen 244), medía 2 mm y nódulo solido del segmento lingular de 6 mm (imagen 259) que medía 3 mm. Ha aparecido pequeño nódulo de 2 mm en región subpleural del lóbulo medio y nódulo de 3 mm en LII (imagen 213). Enfisema centrolobulillar y paraseptal, con algunas bulas, de predominio superior. Pequeños nódulos calcificados agrupados en los lóbulos inferiores, sin cambios. Superficies pleurales y pericardio sin alteraciones. Corazón de tamaño normal. Grandes vasos mediastínicos de trayecto y calibre normales. No se observa linfonodos mediastínicos aumentados de tamaño. Esqueleto torácico sin lesiones traumáticas ni infiltrativas evidentes. Reservorio de quimioterapia en región pectoral derecha con extremo distal en vena cava superior. Pequeño nódulo subcutáneo paraesternal izquierdo de 10 mm, sin cambios, pudiera corresponder a quiste.
IMPRESIÓN: Nódulos pulmonares bilaterales compatibles con implantes secundarios, algunos han aumentado de tamaño, mientras que los más grandes se encuentran sin cambios significativos. Enfisema pulmonar.